Informe de TC de tórax
Hallazgos: Árbol tráqueo-bronquial principal permeable. Grandes vasos mediastínicos de trayecto y calibre normal. Pequeños nódulos pulmonares bilaterales, sin cambios con respecto a exámenes previos. No se observa derrame pleural. No se observa linfonodos mediastínicos aumentados de tamaño. Linfonodos axilares bilaterales aumentados de tamaño, sin cambios. Corazón de tamaño normal.
Impresión: Pequeños nódulos pulmonares bilaterales, estables en tamaño. Adenopatías axilares bilaterales, sin cambios.